Informe de TC de tórax

Descripción de hallazgos:
Tráquea y bronquios principales permeables. Bronquio traqueal al lóbulo superior derecho. Traqueocele retrocarinal y bronquiocele anterior derecho, sin cambios. Ha desaparecido la opacidad en vidrio esmerilado del segmento basal anterior del lóbulo inferior derecho. No han aparecido focos de condensación ni nódulos pulmonares sospechosos. Superficies pleurales sin alteraciones. Corazón de tamaño normal. Pericardio fino. Aorta de calibre normal. Arteria pulmonar mide 26 mm. Vena cava superior izquierda persistente que drena al seno coronario, como variante anatómica. Esófago torácico dilatado, lateralizado a derecha, sin cambios. No se observan linfonodos aumentados de tamaño. Esqueleto tóracico sin lesiones destructivas. Fusión parcial de los arcos posteriores de las 4ta y 5ta costillas derechas.

Impresión:
Resolución completa del nódulo en vidrio esmerilado del lóbulo inferior derecho. Sin evidencia de diseminación torácica. Resto sin cambios.